TC de tórax

Hallazgos:
Vía aérea central permeable. Engrosamiento difuso de las paredes bronquiales e impactaciones mucosas en la vía aérea distal, especialmente en lóbulos inferiores. No se observa focos de condensación. Han aparecido pequeños nódulos sólidos de hasta 9 mm en los segmentos basales del lóbulo inferior derecho, anteromedial y basal posterior izquierdos, lóbulo medio y língula, principalmente en relación a lps septos y a las cisuras. Pequeños nódulos poligonales adyacentes a la cisura menor derecha de 3 mm (imagen 119) y otro de 5 mm en la cisura mayor izquierda (Imagen 112) con aspecto de linfonodos intrapulmonares. Cambios fibrocicatriciales del ápex pulmonar izquierdo y la periferia de la língula, de aspecto actínico. Engrosamientos septal liso basal pulmonar derecho, algo mayor que en estudio previo. Enfisema centroacinar confluente. Leve enfisema paraseptal. Superficies pleurales sin alteraciones. Corazón de tamaño normal. No se observa derrame pericárdico. Grandes vasos mediastínicos de trayecto y calibre normales. Adenopatía paratraqueal inferior izquierda de 10 mm, hiliares izquierdas de hasta 10 mm e hiliares derechas de 7 mm, no presentes en examen previo. Nódulo tiroideo derecho. Cambios postquirúrgicos de mastectomía total izquierda. Extenso compromiso óseo secundario del esqueleto torácico, con múltiples lesiones en todos los cuerpos vertebrales y elementos posteriores, costales bilaterales, escapulares y esternales, con aumento de los implantes a nivel humeral y escapular derecho. Fracturas consolidadas costales izquierdas.

Impresión:
Aparición de múltiples pequeños nódulos pulmonares y de adenopatías mediastínicas e hiliares. Aumento del compromiso óseo metastásico humeral y escapular derecho. Cambios actínicos del parénquima pulmonar izquierdo. Enfisema centroacinar parcialmente confluente y leve enfisema paraseptal, estable. Nódulo tiroideo derecho.